Hallazgos: Tubo traqueal bien situado, a 33 mm de la carina.Vía aérea principal permeable. Focos de condensación y vidrio esmerilado que comprometen los segmentos apicoposterior del lóbulo superior izquierdo, gran parte de los lóbulos inferiores, especialmente a izquierda y otro más pequeño en el segmento posterior del lóbulo superior derecho. Grandes vasos mediastínicos de calibre conservado. Corazón de tamaño normal. No se observa derrame pericárdico. Líquido pleural laminar izquierdo. Algunos linfonodos mediastínicos menores de 10 mm. Calcificaciones hiliares izquierdas. Sonda enteral avanzada a estómago. Catéter central derecho con extremo distal en vena cava superior. Nódulo sólido mamario derecho de 11 mm. No se identifican lesiones óseas de carácter destructivo.
Impresión diagnóstica: Neumonía multifocal. Nódulo mamario derecho.